Descripción de hallazgos:
Árbol traqueo-bronquial principal permeable. Pulmones sin imágenes de condensación ni nódulos mayores a 4 mm. Atelectasias subsegmentarias en ambos lóbulos inferiores. Corazón de tamaño normal. Pericardio fino, sin derrame. Grandes vasos mediastínicos de trayecto y calibre normales. Se observa dos linfonodos prepericárdicos derechos, de leve mayor tamaño, actualmente miden 9 y 13 mm de diámetro mayor (previamente medían 8 y 11 mm respectivamente). En el arco anterior de la séptima costilla derecha persiste lesión expansiva de partes blandas, que compromete ampliamente ambas corticales óseas, de aproximadamente 45 x 64 x 61 mm en sus ejes transverso, anteroposterior y longitudinal respectivamente, sin cambios significativos.

Impresión:
Lesión de aspecto neoplásico del 7° arco costal derecho, compatible con implante secundario, sin cambios. Adenopatías pre-pericárdicas derechas, de leve mayor tamaño que en estudio previo.